TC DE TÓRAX
HALLAZGOS: Tiroides difusamente aumentada de tamaño, con imágenes nodulares de densidad heterogénea, extendiéndose a derecha hasta el mediastino a nivel de la bifurcación de la arteria pulmonar, desplazando las estructuras adyacentes, especialmente la tráquea la cual se encuentra rechazada hacia posterolateral izquierdo, aunque permeable. Produce además compresión de la vena yugular interna derecha, la que no se representa completamente tras la inyección de medio de contraste. Existe desarrollo de circulación colateral en el plano subcutáneo de la pared anterior del tórax con drenaje a través de la vena mamaria interna derecha. La vena cava superior se encuentra permeable y de calibre conservado aunque comprimida por la masa. Aorta permeable y de calibre normal, con desplazamiento hacia lateral izquierdo del cayado aórtico. Corazón de tamaño normal. No se observa linfonodos mediastínicos mayores de 10 mm. Pulmones bien insuflados, sin imágenes de condensación. No se observa derrame pleural ni neumotórax. Nódulo pulmonar sólido de 5 mm paracisural en el segmento ápico posterior del lóbulo superior izquierdo. Nódulo sólido de 4 mm en el segmento basal lateral del lóbulo inferior izquierdo.
IMPRESIÓN: Gran bocio multinodular endotorácico con compresión de estructuras vasculares y vía aérea superior. Nódulos pulmonares izquierdos de naturaleza indeterminada.